INFORME DE TC DE TÓRAX
HALLAZGOS: Árbol tráqueo-bronquial principal permeable. Grandes vasos mediastínicos de trayecto y calibre normal. Pulmones bien insuflados. Nódulos calcificados en segmento posterior del LID y segmento anteromedial del LII de 5 y 3 mm respectivamente. Pequeñas opacidades centrolobulillares en región apical del LSD. No se observa derrame pleural. Linfonodos mediastínicos con diámetro menor a 10 mm. Algunos linfonodos paratraqueales, sobcarinales e hiliares calcificados. Corazón de tamaño normal. Nodulo solido de 9 mm en el cuerpo glandular de la mama derecha.
IMPRESIÓN DIAGNÓSTICA: Nódulos pulmonares calcificados en ambos lóbulos inferiores. Nódulo mamario derecho.